Hallazgos:
Examen adquirido en espiración. Árbol traqueobronquial principal permeable. Los focos pulmonares han disminuido significativamente de tamaño, sin embargo, persisten densidades reticulares periféricas, bandas subpleurales y en particular, en los lóbulos inferiores distorsión de la arquitectura pulmonar, marcada disminución de volumen y algunas bronquiolectasias por tracción, lo que puede indicar fenómenos de fibrosis residual. No se observa derrame pleural, ni pericárdico. Grandes vasos mediastínicos de calibre normal. Catéter central subclavio derecho con extremo distal en unión cavoatrial. Corazón de tamaño normal, con Stent en tronco coronario izquierdo. No se observan linfonodos mediastínicos mayores de 10 mm. Esqueleto torácico sin lesiones óseas de carácter agresivo. Sonda enteral con extremo distal infradiafragmático.

Impresión:
Control neumonía multifocal por COVID-19 con significativa disminución de los focos pulmonares y persistencia de lesiones que pueden traducir fibrosis residual .